INFORME DE TC DE TÓRAX

ANTECEDENTES:
Sepsis severa, falla renal asociada y posible disfunción del VD, sospecha de tromboembolismo pulmonar.

HALLAZGOS:
Artefacto por movimiento respiratorio, mayor en las bases y adquisición en espiración. Adecuado contraste de la arteria pulmonar y sus ramas, no se observaron defectos de llenado compatibles con trombos. Tronco de la arteria pulmonar de calibre normal, mide 26 mm. Corazón aumentado de tamaño, por dilatación de los ventrículos, relación VD/VI menor de 1. Calcificaciones en arterias coronarias, no se observa derrame pericárdico. Aorta torácica de calibre normal, con algunas calcificaciones parietales, así como en los troncos supraaórticos. No se observa derrame pleural. No se observaron adenopatías. Vía aérea principal permeable, secreciones en el bronquio fuente derecho. Tubo traqueal en posición alta, a 12 cm de la carina. Engrosamiento septal liso pulmonar bilateral y del intersticio axial leve. Focos de condensación - atelectasia que comprometen el segmento posterior del lóbulo superior derecho y las porciones posteriores de los lóbulos inferiores. No se observa neumotórax. Catéter central yugular izquierdo con extremo distal en vena innominada. Sin lesiones óseas de carácter agresivo.

IMPRESIÓN:
Sin evidencias de tromboembolismo pulmonar. Dilatación biventricular. Tubo traqueal en posición alta. Algunos signos de edema pulmonar. Condensaciones - atelectasias bilaterales. Ateromatosis aortocoronaria.